DESCRIPCIÓN DE HALLAZGOS:
Cambios postquirúrgicos de segmentectomía superior derecha. Tráquea y bronquios principales permeables. Nódulo de 4 mm del segmento medial del lóbulo medio (imagen 164). No han aparecido nuevos nódulos pulmonares ni condensaciones. Tenue vidrio esmerilado subpleural del lóbulo superior derecho, que no se resuelve tras prono. Persiste banda parenquimatosa del lóbulo inferior derecho. Superficies pleurales sin alteraciones. Corazón de tamaño normal. Pericardio fino. Grandes vasos mediastínicos de trayecto y calibre normal. No se observan linfonodos mayores de 10 mm. Pequeño hemangioma del cuerpo vertebral de T11.

IMPRESIÓN:
Pequeño nódulo pulmonar derecho inespecífico, sin cambios.